Informe de TC de tórax

Hallazgos:
Vía aérea principal permeable. No se observan focos de condensación ni nódulos sospechosos. Nódulo sólido de 3 mm en el segmento anterior del lóbulo superior izquierdo (imagen 79). No se identifica derrame pleural ni pericárdico. Corazón de tamaño normal. Grandes vasos mediastínicos de calibre normal. No se observan linfonodos mayores de 10 mm. No se identifican lesiones óseas de aspecto agresivo. Foco esclerótico de 3 mm en el cuerpo vertebral C7, no agresivo. Clips en el lecho vesicular.

Impresión:
Examen sin hallazgos significativos.